Tomografía computada de tórax
Hallazgos: Tráquea y bronquios principales de calibre conservado y permeables. Tronco de la arteria pulmonar, arco aórtico y vasos supraaórticos de calibre conservado y permeables. Cavidades cardiacas sin alteraciones. No se observa derrame pericárdico. No se observa adenopatías mediastínicas. Atelectasia y condensación de segmentos basales de ambos lóbulos inferiores, asociado a derrame pleural bibasal mayor a izquierda. No se observa nódulos. No se observa neumotórax.
Impresión diagnóstica: Atelectasia y condensación de segmentos basales de los lóbulos inferiores asociado a derrame pleural bibasal mayor a izquierda.